Hallazgos:
Adecuada opacificación de arteria pulmonar y sus ramas. Calibre de la arteria pulmonar conservado. No se observan imágenes sugerentes de trombos intraluminales. Extenso derrame pleural bilateral, mayor a izquierda, asociado a atelectasia de los lóbulos inferiores. Cámaras cardíacas de tamaño conservado. Relación ventrículo derecho - ventrículo izquierdo menor a 1. Arbol tráqueo bronquial permeable. No se observa derrame pericárdico. Areas de vidrio esmerilado en segmentos anteriores de lóbulos superiores. Linfonodos paracardiacos de aproximadamente 7 mm, sin cambios. Linfonodo supraclavicular izquierdo de 12 mm. Linfonodos yugulares inferiores izquierdos de 17 mm y 9 mm., ya presentes en examen previo, sin variaciones.

Impresión diagnóstica:
Examen negativo para tromboembolismo pulmonar. Derrame pleural mayor a izquierda asociado a atelectasia bibasal. Opacidad en vidrio esmerilado en segmentos anteriores de lóbulos superiores de carácter inespecifico. Adenopatías cervicales inferiores izquierdas y supraclavicular ipsilateral.